Hallazgos: Vía aérea principal permeable. No se observa focos de condensación. Han aparecido nódulos pulmonares en los segmentos anteriores de los lóbulos superiores, el mayor de 5 mm a izquierda y en segmento lateral del lóbulo medio de 3 mm. También ha aparecido un nódulo sólido de 11 mm en el segmento basal anterior del lóbulo inferior derecho y otro de 3 mm en el segmento basal lateral de dicho lóbulo. Un pequeño nódulo de 2 mm del segmento basal anterior del lóbulo inferior derecho actualmente mide 8 mm. Los restantes nódulos pulmonares previamente descritos no muestran variaciones significativas de tamaño. No se observa derrame pleural. Pequeña hernia diafragmáticas posteriores bilaterales con contenido adiposo. Grandes vasos mediastínicos de calibre y trayecto normales, con algunas placas de ateroma parietales aórticas. Corazón de tamaño normal. Linfonodos mediastínicos de tamaño conservado. Catéter reservorio en pared torácica anterior derecha con extremo distal en aurícula derecha. Nódulo hipodenso tiroídeo izquierdo de 8 mm., sin cambios.
Impresión: Nódulos pulmonares bilaterales de mayor número y tamaño que en examen previo, compatibles con implantes secundarios. Ateromatosis aórtica.